TOMOGRAFÍA COMPUTADA DE TÓRAX
HALLAZGOS: Tráquea y bronquios principales permeables. Escasas secreciones en el bronquio fuente izquierdo. Bronquiectasias cilíndricas escasas en lóbulo medio y lóbulo inferior derecho, sin cambios. Bronquiectasias quísticas y cilíndricas en el lóbulo inferior izquierdo, con persistencia del contenido hipodenso nodular en su interior en el segmento basal lateral, sin cambios significativos. No se identifican focos de condensación. Nódulo poligonal apical del derecho, de 6 mm, sin cambios (imagen 49). No se identifica derrame pleural ni pericárdico. Pequeños engrosamientos pleuroparenquimatosos posteriores en los lóbulos superiores, inespecíficos. Corazón de tamaño normal. Grandes vasos mediastínicos permeables. Leve dilatación de la porción sinusal de la raíz aórtica. Pequeña placa calcificada del arco aórtico. No se observan linfonodos aumentados de tamaño. Tiroides aumentada de tamaño, con nódulos hipodensos bilaterales. No se identifican lesiones óseas traumáticas ni infiltrativas.
IMPRESIÓN: Bronquiectasias bilaterales, mayores en el lóbulo inferior izquierdo, con imagen sugerente de micetoma, sin cambios. Bocio nodular. Ateromatosis aórtica.